TC de tórax

Hallazgos:
Árbol traqueo bronquial principal permeable. Cámaras cardíacas aumentadas de tamaño en forma global. Placas calcificadas en aorta ascendente, arco aórtico y aorta descendente. Calcificaciones en arterias coronarias. Septos engrosados. Discreto aumento de grosor del intersticio axial peribroncovascular. Pequeña formación quística aislada en el segmento anterior del lóbulo superior derecho. No se observa derrame pleural. No se observa linfonodos mediastínicos aumentados de tamaño. En el riñón derecho se identifica una imagen sospechosa de masa sólida, de aproximadamente 4.5 cm de diámetro, la que se sugiere estudiar en forma dirigida. Aerobilia.

Impresión:
Los septos interlobulillares, engrosados, pueden representar edema por congestión secundario a falla cardíaca vs linfangitis carcinomatosa. Masa renal derecha que se sugiere estudiar en forma dirigida. Ateromatosis cálcica aórtica y coronaria.